Tomografía computada de tórax
Hallazgos: Árbol traqueo-bronquial principal permeable. Pulmones adecuadamente insuflados, sin imágenes de condensación. Persisten los nódulos pulmonares visualizados previamente sin cambios significativos de morfología o tamaño. El mayor de ellos ubica en el lóbulo inferior derecho relacionado a una sutura pulmonar y mide 15 mm (imagen 266). No se observa derrame pleural Corazón de tamaño normal. Pericardio sin alteraciones. Ateromatosis coronaria. Grandes vasos mediastínicos permeables. Ateromatosis aórtica. Discreto aumento de diámetro del tronco de la arteria pulmonar. Mide 30 mm. No se observan linfonodos mediastínicos aumentados de tamaño. Algunos algo prominentes, miden hasta 8 mm en el mediastino prevascular y otro calcificado, subcarinal. Esqueleto torácico con cambios degenerativos multisegmentarios. Un hemangioma de 8 mm en el cuerpo de T9. Pequeña hernia hiatal, sin signos de complicación actual, con algunas várices periesofágicas.
Impresión: Nódulos pulmonares bilaterales sin cambios. Ateromatosis aórtica y coronaria. Aumento del diámetro del tronco de la arteria pulmonar.